Tomografía computada de tórax

Hallazgos:
Cambios quirúrgicos en el lóbulo superior izquierdo. Adyacente a la sutura se observa una opacidad en vidrio esmerilado pequeña, de 7 mm. Opacidad focal en vidrio esmerilado adyacente a la cisura mayor izquierda sin componente sólido, de 10 mm (imagen 79). En el lóbulo superior derecho también se observan pequeñas opacidades en vidrio esmerilado menor de 10 mm, presentes previamente y sin cambios. Opacidad focal en vidrio esmerilado y sólida de morfología irregular en el segmento basal anterior derecho de 15 mm que ha aumentado de tamaño al comparar con estudio previo, medía 9 mm del año 2009. No se observa derrame pleural. Aorta torácica y arteria pulmonar de calibre conservado. Placas de ateroma en la pared aórtica y arterias coronarias. Corazón de tamaño normal. Calcificaciones en la válvula aórtica. Linfonodos hiliares y mediastínicos de tamaño normal. Estructura ósea sin lesiones destructivas o infiltrativas.

Impresión:
Cambios quirúrgicos en el lóbulo superior izquierdo. Nódulo con componente sólido en el segmento basal anterior derecho que ha aumentado de tamaño al comparar con estudio anterior, sospechoso.